Tomografía computada de tórax

Hallazgos:
Tráquea y bronquios fuentes permeables. Grandes vasos mediastínicos de calibre y trayecto conservado. Pulmones bien insuflados. Presentan áreas en vidrio esmerilado de ligera mayor cuantía que en estudio previo y septos engrosados. Las condensaciones de los segmentos basales de los lóbulos inferiores han disminuido con respecto a estudio previo. El derrame pleural es de ligera menor cuantía. Enfisema centro-lobulillar. Corazón de tamaño conservado. No se observa derrame pericárdico. Calcificaciones a nivel del arco aórtico y aorta descendente. Linfonodos mediastínicos discretamente aumentados de tamaño, sin cambios Sonda naso enteral avanzada a abdomen.

Impresión:
Disminución de las condensaciones basales bilaterales en ambos lóbulos inferiores. El compromiso en vidrio esmerilado y los septos engrosados pueden representar signos de congestión pulmonar.